Informe de TC de tórax

Hallazgos:
Árbol traqueo-bronquial principal permeable. Han desaparecido las opacidades en vidrio esmerilado de los lóbulos superiores. Ha disminuido significativamente el derrame pleural a derecha y desaparecido a izquierda. Algunas atelectasias subsegmentarias basales bilaterales. No se observa nódulos de aspecto sospechoso del parénquima pulmonar. Pequeño quiste pulmonar de 10 mm en el lóbulo medio, inespecífico. Corazón de tamaño normal. No se observa engrosamiento ni derrame pericárdico. Grandes vasos mediastínicos de calibre y trayecto conservado. Calcificaciones del arco aórtico, de los troncos supraaórticos y de las vávulas mitral y aórtica. Los linfonodos mediastínicos y cervicales inferiores aumentados de tamaño, visibles en estudios previos no presentan cambios significativos. Una de las masas paravertebral izquierda, a la altura de arteria pulmonar derecha ha disminuido de tamaño, mide 26 x 27 mm y media 33 x 30 mm. Las restantes masas y nódulos paravertebrales bilaterales, persisten de similar tamaño a estudios previos. No se observa lesiones óseas destructivas en esqueleto torácico. Cambios degenerativos en la columna lumbar. Tiroides disminuida de tamaño, heterogénea.

Impresión:
Desaparición de las opacidades en vidrio esmerilado bilaterales. Disminución significativa del derrame pleural a derecha y desaparición a izquierda. Masas paravertebrales, adenopatías mediastínicas y cervicales sin cambios significativos.